TC de tórax
Hallazgos: Árbol traqueobronquial principal permeable. No se observa imágenes de condensación. Atelectasias subsegmentarias bibasales. Pequeños nódulos de 3 mm en el segmento anterior de lóbulo superior derecho (imagen 140) y de 2 mm en el segmento basal posterior del lóbulo inferior izquierdo (imagen 191). Derrame pleural laminar bilateral. Corazón de tamaño normal. Grandes vasos mediastínicos de trayecto y calibre normales. No se observa linfonodos mediastínicos aumentados de tamaño. Esqueleto torácico sin lesiones traumáticas ni destructivas.
Impresión: Pequeños nódulos pulmonares bilaterales de naturaleza indeterminada. Derrame pleural laminar bilateral.